Tomografía computada de tórax
Hallazgos: Acentuado artefacto de movimiento respiratorio, que limita en forma importante la valoración del territorio a estudiar. Se obtuvo opacificación adecuada del tronco y las ramas de la arteria pulmonar con el contraste endovenoso. El tronco de la arteria pulmonar tiene un calibre de 26 mm., y se ve permeable al igual que sus dos ramas principales, las ramas lobares se ven permeables y la valoración desde el nivel segmentario no es posible debido a artefacto de movimiento respiratorio. No hay opacidades pulmonares subgerentes de infarto pulmonar. Ocupación parcial del lumen del bronquio interlobar derecho por material hipodenso que parece corresponder a secreciones. No observo derrame pleural ni pericárdico. Aorta torácica de calibre normal con calcificación parietal del arco y del segmento descendente. No hay adenopatías mediastínicas. Corazón de tamaño aumentado con dilatación de la aurícula izquierda.